TC DE TÓRAX
DESCRIPCIÓN DE HALLAZGOS: Ha disminuido la cuantía del derrame pleural bilateral, actualmente es moderado, mayor a derecha. Han aparecido focos de condensación adyacentes a los segmentos basales atelectasiados de ambos lóbulos inferiores, además se ha atelectasiado el segmento lateral del lóbulo medio, progresando con condensación del parénquima adyacente. No es posible observar los defectos de llene en arterias pulmonares descritos en estudio anterior bajo esta técnica. Árbol traqueobronquial principal permeable. Se ha dilatado el extremo superior traqueal por sobre distensión del cuff, hasta un diámetro de 29 mm, con irregularidad de la pared posterior. Se observan algunas secreciones mucosas dentro del lumen traqueal. Tubo endotraqueal con su extremo distal en el tercio inferior traqueal. Superficie pleural y pericardio sin alteraciones. Corazón de tamaño aumentado, por crecimiento auricular principalmente izquierdo. Calcificación en el anillo mitral. Grandes vasos mediastínicos de trayecto y calibre conservados. El tronco de la arteria pulmonar mide 25 mm. No se observan linfonodos mediastínicos aumentados de tamaño. Esqueleto torácico sin lesiones de aspecto traumático ni sustitutivo. Espondilosis dorsal. Catéter venoso central sin cambios.
IMPRESIÓN: Sobredistensión del cuff del tubo traqueal Focos de condensación en el lóbulo medio y en ambos lóbulos inferiores pulmonares, compatibles con zonas de infarto pulmonar, según hallazgos del estudio anterior. Derrame pleural bilateral moderado. Atelectasias de segmentos basales de ambos lóbulos inferiores y del segmento lateral del lóbulo medio. Corazón aumentado de tamaño.